INFORME DE TC DE TÓRAX

HALLAZGOS:
Tráquea y bronquios permeables, de calibre conservado. Parénquima pulmonar de estructura normal, sin focos de condensación ni nódulos mayores de 3 mm. Superficies pleurales normales, sin derrame. Leve engrosamiento pleural y pequeña calcificación pleural izquierda, inespecífica. Grandes vasos mediastínicos de trayecto y calibre conservado. Placas de ateroma calcificadas en la pared aórtica y en arterias coronarias. Corazón de tamaño normal. Pericardio sin alteraciones. Linfonodos hiliares y mediastínicos de tamaño normal. Pequeña hernia hiatal por deslizamiento .

IMPRESIÓN:
Arterioesclerosis aórtica y coronaria. Pequeña hernia hiatal.